Tomografía computada de tórax

Descripción de hallazgos:
Adecuado contraste de arteria pulmonar y ramas principales. Respecto a examen previo, han disminuido significativamente los trombos descritos, persistiendo algunos defectos de llene lineales en ramas subsegmentarias del segmento apical del lóbulo superior derecho y ramas segmentarias del lóbulo medio y segmento basal anterior del lóbulo inferior derecho. Falta de representación de las arterias pulmonares para los segmentos basales posterior, lateral y medial del lóbulo inferior derecho, que puede estar dado por flujo enlentecido. No se observan nuevas imágenes de trombos. El tronco de la arteria pulmonar mide aproximadamente 33 mm. Corazón globalmente aumentado de tamaño, con una relación VD/VI menor de 1. Se observan imágenes hipodensas en la región apical del VI que corresponden a trombos. Impresiona también persistir un trombo distal en el VD. Leve derrame pericárdico. Calcificaciones en arterias coronarias. Aorta de calibre conservado. Linfonodos mediastínicos e hiliares derechos levemente aumentados de tamaño, sin cambios. Vía aérea central permeable, con algunas imágenes de secreciones en el lumen y leve engrosamiento de las paredes bronquiales. Los focos de condensación heterogéneos del segmento anterior del lóbulo superior derecho, lateral del lóbulo medio y parte del lóbulo inferior derecho han disminuido de tamaño y las opacidades en vidrio esmerilado previamente descritas prácticamente han desaparecido. Escasas imágenes de enfisema paraseptal y centrolobulillar en lóbulos superiores. Nódulos pulmonares bilaterales sin cambios. Leve derrame pleural derecho de mayor cuantía que en examen previo, aunque previamente existía un catéter de drenaje que se ha retirado. No se observa neumotórax.

Impresión diagnóstica:
Control de tromboembolismo pulmonar derecho, con disminución de imágenes de trombos previamente descritas. Focos de condensación pulmonares derechos compatibles con infartos pulmonares, de menor tamaño que en examen previo. Derrame pleural derecho de leve mayor cuantía. Aumento de calibre de la arteria pulmonar. Cardiomegalia y leve derrame pericárdico. Trombos intracavitarios en el VI y VD. Ateromatosis cálcica de arterias coronarias.